Descripción de hallazgos:
Vía aérea central permeable. Escasas imágenes de impactación mucosa bronquial en lóbulo medio. No se identifican nódulos pulmonares sospechosos. En el mediastino no se demostró adenopatías, corazón y los grandes vasos son de calibre y trayecto normales. Reservorio en la pared torácica superior derecha con extremo distal de su catéter en la vena cava superior. La pleura, y el pericardio no muestran alteraciones. En estructura ósea no observo lesiones destructivas.

Impresión diagnóstica:
Sin evidencia de diseminación torácica.